TC de tórax

Hallazgos:
Árbol tráqueo-bronquial principal permeable. Grandes vasos mediastínicos de trayecto y calibre normal. Pulmones bien insuflados, sin imágenes de condensación ni nódulos. Leve engrosamiento septal en ambos pulmones. Leve derrame pleural bibasal. Aumento de la atenuación del tejido adiposo medistaínico y subcutaneo compatible con edema. No se observa linfonodos mediastínicos aumentados de tamaño. Corazón de tamaño normal. No se observa derrame pericárdico.

Impresión:
Leve engrosamiento septal compatible con edema pulmonar. No hay signos de enfermedad pulmonar intersticial.